TOMOGRAFÍA COMPUTADA DE TÓRAX

DESCRIPCIÓN DE HALLAZGOS:
Adecuada opacificación de arteria pulmonar, la que se observa de calibre normal a nivel de su tronco principal (29 mm). No se observan defectos de llene sugerentes de trombos, ni tampoco de sus ramas principales y segmentarias. Cavidades cardiacas de tamaño normal, con relación ventrículo derecho/izquierdo menor a uno, normal. Aorta torácica permeable, de trayecto y calibre habitual. Traquea y bronquios principales permeables. Linfonodos mediastínicos, paratraqueales y paraaórticos de tamaño dentro de límites normales. Parénquima pulmonar sin alteraciones, en especial no se identifican nódulos pulmonares. Leve a moderado derrame pleural derecho, asociado a pequeña atelectasia pasiva segmentaria adyacente. No se observan signos de neumotórax.

IMPRESIÓN DIAGNÓSTICA:
Examen negativo para TEP. Leve a moderado derrame pleural derecho, asociado a pequeña atelectasia pasiva segmentaria